Informe de TC de tórax
Hallazgos: Árbol tráqueo-bronquial principal permeable. Grandes vasos mediastínicos de trayecto y calibre normal. Tronco de arteria pulmonar mide 18 mm. Corazón de tamaño normal. Pulmones bien insuflados, sin imágenes de condensación ni nódulos. No se observa derrame pleural. No se observa linfonodos mediastínicos aumentados de tamaño. Adenopatia axilar izquierda con centro necrótico, de 12 mm. Defecto de llene en vena vertebral izquierda.
Impresión: Examen sin hallazgos de diseminación intratorácica. Adenopatia axilar izquierda, de menor tamaño respecto a examen previo. Defecto de llene en vena vertebral izquierda, sugerente de trombo, visible en examen previo.